INFORME DE TC DE TÓRAX

HALLAZGOS:
Aorta torácica de calibre y trayecto conservados en todos sus segmentos. Anillo valvular de 20 mm, Porción sinusal de 27 mm Unión sino-tubular de 20 mm Aorta ascendente: 35 mm Arco aortico: 25 mm Aorta descendente: 22 mm El origen de la coronaria izquierda es a 3 mm sobre la unión sino-tubular. Leve ateromatosis calcificada en la porción inferior del cayado aórtico y vasos supra aórticos. El tronco de la arteria pulmonar de 22 mm de diámetro. Corazón de tamaño normal. Calcificaciones en arterias coronarias. Linfonodos mediastínicos de tamaño normal. Superficies pleurales y pericardio sin alteraciones. Árbol traqueo-bronquial principal permeable. Pulmones adecuadamente insuflados, sin imágenes de condensación. Nódulo poligonal de 6 mm, pericisural (imagen 93). Esqueleto torácico sin lesiones.

IMPRESIÓN DIAGNÓSTICA:
Leve ateromatosis aortica y de vasos supraaorticos. Nódulo pulmonar con aspecto de linfonodo intrapulmonar.